Hallazgos:
Arteria pulmonar bien contrastada. No se observa defectos de llene sugerentes de trombos. El tronco de la arteria pulmonar se observa discretamente dilatada (3.1 cm). Cámaras cardiacas de tamaño dentro de rangos normales. No se observa derrame pericárdico. Neumomediastino anterior. Fenómenos atelectásico en ambos lóbulos inferiores. Árbol tráqueo bronquial principal permeable.